TC de tórax

Hallazgos:
Examen limitado por artefacto de movimiento respiratorio. Árbol traqueo bronquial principal permeable. En el parénquima pulmonar se ve nódulo de 4.5 mm en segmento lingular inferior. Nódulo de 4 mm adosado a la pleura en segmento lingular superior. Nódulo de 4 mm densamente calcificado en segmento lateral del lóbulo medio. No observo aérea de condensación. No observo derrame pleural. Corazón de tamaño normal. Aorta y arteria pulmonar de calibre conservado. Adenopatías en la región para cardiaca anterior de hasta 1 cm. No observo derrame ni calcificaciones del pericardio. Adenopatías densamente calcificadas del hilio pulmonar derecho.

Impresión:
Nódulos pulmonares no calcificados, de aspecto indeterminado. Adenopatías paracardiacas anteriores.